TOMOGRAFÍA COMPUTADA DE TÓRAX

ANTECEDENTES:
Cáncer testicular operado Quimioterapia. Se compara con tomografía de julio de 2019.

HALLAZGOS:
Vía aérea principal permeable. No se observa focos de condensación ni nódulos pulmonares sospechosos. Superficies pleurales y pericardio sin alteraciones. Aorta torácica permeable y de calibre conservado. Tronco de la arteria pulmonar de calibre normal, mide 22 mm. En este estudio no angiográfico se identifica un dudoso defecto de llene a nivel del origen de la rama de la arteria pulmonar para el segmento ápico posterior del lóbulo superior izquierdo. Grandes vasos mediastínicos permeables y de calibre normal. Corazón con leve dilatación del VI, sin cambios. Linfonodos mediastínicos e hiliares de tamaño normal. Hiperplasia tímica leve, que no ha variado significativamente. Esqueleto torácico sin lesiones de aspecto agresivo.

IMPRESIÓN DIAGNÓSTICA:
Estudio sin evidencia de diseminación torácica. Imagen sospechosa de trombo embolismo pulmonar en rama segmentaria del lóbulo superior izquierdo, sin signos de sobrecarga ventricular. Pudiera ser también de origen artefactual por menor flujo. Se sugiere considerar control con angio tomografía